TOMOGRAFÍA COMPUTADA DE TÓRAX

HALLAZGOS:
Examen técnicamente adecuado, con buena opacificación de la arteria pulmonar y sus ramas. No se observan defectos de llene en el árbol arterial pulmonar compatibles con trombos. Tronco de la arteria pulmonar de 24 mm de diámetro. Cámaras cardiacas de tamaño conservado, con relación VD/VI < 1. Grandes vasos mediastínicos sin alteraciones. No se observan linfonodos mediastínicos aumentados de tamaño. Superficies pleurales y pericardio sin alteraciones. Árbol traqueo-bronquial principal permeable. Pulmones adecuadamente insuflados, sin imágenes de condensación. En el segmento medial del lóbulo medio se identifica nódulo sólido parcialmente calcificado de 6,5 mm (imagen 193), otros nódulos de 3 mm en el segmento lateral del lóbulo medio (imagen 162), segmento superior del lóbulo inferior derecho (imagen 196) y segmento posterior del lóbulo superior derecho (imagen 89) también persisten sin cambios. Esqueleto torácico sin lesiones destructivas. Espondilosis dorsal.

IMPRESIÓN:
Examen sin evidencias de tromboembolismo pulmonar. Nódulos pulmonares derechos, sin cambios respecto a estudio previo.